Informe de TC de tórax

Hallazgos:
Leve artefacto de movimiento. Adecuado contraste de arteria pulmonar y ramas principales. No se observa defectos de llene sugerentes de trombos. Tronco de la arteria pulmonar de calibre normal, mide 23 mm. Corazón de tamaño normal, con relación ventrículo derecho - ventrículo izquierdo menor a 1. Aorta torácica permeable y de calibre conservado. No se observa linfonodos mediastínicos aumentados de tamaño. Vía aérea principal permeable. No se observa imágenes de condensación. No se observa derrame pleural ni neumotórax.

Impresión:
Examen sin evidencias de tromboembolismo pulmonar.